INFORME DE TC DE TÓRAX

HALLAZGOS:
Árbol tráqueo-bronquial principal permeable. Engrosamiento de los septos interlobulillares y el intersticio peribroncovascular, junto a pequeños focos nodulares centrolobulillares mal definidos de vidrio esmerilado en ambos campos de predominio basal. No se observa nódulos pulmonares sospechosos. Banda atelectásica basal izquierda. Mínimo derrame pleural izquierdo. Corazón de tamaño normal. Pericardio sin alteraciones. Grandes vasos mediastínicos de trayecto y calibre normal. No se observa linfonodos mediastínicos aumentados de tamaño. Esqueleto óseo sin lesiones infiltrativas.

IMPRESIÓN DIAGNÓSTICA:
Engrosamiento septal junto a múltiples focos en vidrio esmerilado, como primera posibilidad representan edema pulmonar, parece menos probable hemorragia alveolar.